Informe de TC de tórax
Hallazgos: Se obtiene contraste adecuado de la arteria pulmonar y sus ramas. El tronco de la arteria pulmonar se observa de calibre normal. Defectos de llene no oclusivos en ramas segmentarias de todos los lóbulos pulmonares, en rama del lóbulo medio y lingular y en el extremo distal de ambas ramas interlobares. No se observa signos de sobrecarga del ventrículo derecho. Pulmones bien insuflados, sin sombras de condensación. No se observa masas pulmonares. Nódulo de 5 mm de diámetro en el segmento anterior del lóbulo superior derecho. El árbol traqueo bronquial principal se observa permeable. No se observan linfonodos mediastínicos aumentados de tamaño.
Impresión: Examen positivo para tromboembolismo pulmonar, sin signos de sobrecarga del ventrículo derecho. Pequeño nodulo pulmonar de naturaleza indeterminada.